Tomografía computada de tórax

Hallazgos:
Vía aérea principal permeable. Vidrio esmerilado de distribución periférica y predominio basal, con morfología geográfica, en algunas zonas perilobulillar, asociado a pequeños focos de condensación, mayor en el segmento basal medial del lóbulo inferior derecho. Escaso compromiso en vidrio esmerilado peribroncovascular en el lóbulo inferior izquierdo y en el lóbulo superior derecho. No se observa derrame pleural. Cisura accesoria en el lóbulo inferior derecho, como variante anatómica. Nódulo de 6 mm en el segmento lateral del lóbulo medio, sólido y también de 6 mm en la língula. Pequeños nódulos calcificados bilaterales, benignos. No se observan fibrosis. Bandas parenquimatosas arciformes bibasales. Grandes vasos mediastínicos de calibre normal. Corazón de tamaño normal. Leve derrame pericárdico. No se observaron adenopatías. Calcificación puntiforme en la mama izquierda. No se observa lesiones óseas de carácter agresivo.

Impresión:
Compromiso pulmonar multifocal según lo descrito, por su morfología y distribución pudiera corresponder a neumonía organizada.